Tomografía computada de tórax

Hallazgos:
Cánula de traqueostomía bien posicionada. Irregularidad de la pared de la tráquea cervical asociada a cambios inflamatorios adyacentes, posiblemente en el contexto por quirúrgico. No se observan colecciones. Sonda enteral por esófago torácico con extremo distal a nivel gástrico. Aorta y arteria pulmonar de calibre normales, no observo adenopatías mediastínicas ni hiliares. Cardiomegalia global, calcificación severa de los vasos coronarios. Leve calcificación de la aorta torácica. Vía aérea central permeable, atelectasia subsegmentarias en las bases pulmonares. No observo foco de consolidación, derrame pleural ni neumotórax.

Impresión:
Atelectasia bibasal. No se demostró colecciones. Cambios de aspecto postquirúrgico en la tráquea cervical. Ateromatosis aórtica y coronaria.